TOMOGRAFÍA COMPUTADA DE TÓRAX

HALLAZGOS:
En el mediastino se observa una masa infiltrativa que rodea las estructuras vasculares y sigue las cadenas ganglionares desde el vértice pulmonar hasta la región subcarinal. La masa de mayor tamaño se ubica en la región superior, se asocia a pérdida de visualización de las venas yugulares internas y estenosis significativa del tronco braquiocefálico derecho. El tronco venoso en el izquierdo y la vena subclavia izquierda se observa permeable. Los troncos supraaórticos observan permeables. La lesión rodea parcialmente en nacimiento de estos y el arco aórtico. En la región paratraqueal y subcarinal se visualizan algunas adenopatías mejor definidas, de hasta 18 mm de diámetro. Algunas calcificación en el mediastino, posiblemente residuales. Arteria pulmonar de calibre normal. Corazón de tamaño normal. Adenopatía retrocrural de 13 mm. Leve aumento de las partes blandas paravertebral y derecho en la región superior y la región media a la altura de T9. Leve derrame pleural derecho y marginal a izquierda. No se observan focos de condensación ni nódulos sospechosos. Lesión lítica del aspecto posterior de la cuarta costilla derecha que se asocia a aumento de partes blandas. También se observa una lesión de partes blandas en la escápula izquierda con compromiso óseo. Edema de la región cervical inferior derecha y pared torácica derecha.

IMPRESIÓN:
Masa infiltrativa de aspecto neoplásico en el mediastino, que impresiona en el contexto de un síndrome linfoproliferativo. Oclusión de venas yugulares internas y estenosis significativa del tronco braquiocefálico derecho. Leve derrame pleural derecho. Lesiones óseas de aspecto secundario.